Hallazgos: Tráquea y bronquios principales permeables. Nódulos pulmonares bilaterales que en comparación a estudio de 2009 presentan leve aumento de tamaño, el mayor en el segmento medial del lóbulo medio, mide 7 mm (antes medía 5 mm), sin embargo, se encuentra estable respecto a última TC de mayo de 2014. Un nódulo del segmento basal lateral del LID ha aumentado de 3 a 4 mm desde mayo de 2014 a la fecha (imagen 127) No se observan imágenes de condensación, derrame pleural ni neumotórax. Leve enfisema centrolobulillar bilateral, sin cambios. No se observa linfonodos mediastínicos mayores de 10 mm. Corazón de tamaño normal. Grandes mediastínico de trayecto y calibre conservado. Lesiones óseas escleróticas vertebrales sin cambios.
Impresión: Discreto aumento de tamaño de nódulos pulmonares bilaterales en comparación a estudio de 2009. Leve enfisema pulmonar.